TC DE TÓRAX
HALLAZGOS: Tráquea, bronquio fuente derecho y bronquios segmentarios derechos permeables. El bronquio fuente izquierdo y los bronquios segmentarios tanto para el lóbulo superior, lingula y lóbulo inferior se encuentran de menor calibre y de pared engrosada e irregular, secundario a infiltración neoplásica de una gran masa neoplásica perihiliar cavitada, que se extiende principalmente hacia la lingula. Se observa de mayor tamaño con respecto a examen previo, actualmente mide 87 x 46 x 55 en sus diámetros transverso, anteroposterior y longitudinal, respectivamente. La masa antes descrita invade la pleura mediastínica, la grasa mediastinica adyacente y estenosa la porción distal de la arteria pulmonar izquierda y las arterias segmentarias izquierdas. Se observa extensión de esta masa antes descrita hacia la pleura de la pared torácica antero-lateral izquierda, la cual se observa engrosada y con mayor realce. Impresiona no existir masa de partes adyacentes ni alteración de las estructuras óseas costales a este nivel. Invasión de la vena pulmonar superior izquierda y la aurícula izquierda. Se observan múltiples adenopatías necróticas mediastínicas de ubicación paratraqueal inferior derecha e izquierdas, subaórticas, hiliares izquierdas y subcarinales, de mayor tamaño que en examen previo, miden hasta 54 mm. Se observa estenosis del tronco de la arteria pulmonar izquierda generado por las adenopatías antes descritas y una de ellas impronta la pared superior de la aurícula izquierda. En el LSI se observan múltiples nódulos sólidos y mixtos, algunos de ellos con espiculaciones y que miden hasta 11 mm, que pueden corresponder a implantes secundarios. En el lóbulo inferior izquierdo y en los lóbulos del pulmón derecho se observan múltiples nódulos pulmonares sólidos y en vidrio esmerilado menores a 5 mm, de naturaleza indeterminada. En la periferia pulmonar de ambos campos pulmonares, algo mas acentuado las bases pulmonares, se observan imágenes de retículo-intralobulillar asociado a pequeñas bronquioloectasias por tracción sugerentes de elementos de fibrosis. Severo enfisema centrolobulillar y leve enfisema paraseptal, más acentuado hacia ambos lóbulos superiores. Pequeñas bandas atelectásicas subsegmentarias bibasales. Pleura y pericardio sin derrame. Corazón de tamaño normal lesion hipodensa del VI en su pared anterior. Calcificaciones parietales a nivel del arco aórtico y de aorta descendente. Esqueleto torácico sin lesiones. Hígado de forma y tamaño conservados. En el lóbulo hepático izquierdo se observan 4 lesiones focales hipervasculares con centro necrótico, la mayor mide 5 cm. En el segmento V se observa otra lesión de similares características y que mide 3 cm de diámetro mayor.
IMPRESIÓN: Lesión neoplásica pulmonar hiliar izquierda, que invade las estructuras mediastínicas y pleura de la pared toracica, según lo descrito. Múltiples adenopatías mediastínicas e hiliares izquierdas de aspecto neoplasico. Múltiples nódulos pulmonares, hepáticos y miocárdico compatibles con implantes. Enfisema pulmonar moderado asociado a bronquiolitis respiratoria con fibrosis.